Informe de TC de tórax
Hallazgos: Vía aérea principal permeable. Enfisema pulmonar paraseptal y centrolobulillar leve, algunos quistes de mayor tamaño aéreos de pared fina bibasales. Extenso compromiso pulmonar caracterizado por vidrio esmerilado y engrosamiento septal, constituyendo patrón en "empedrado", de predominio periférico medio basal. No se observa focos de condensación. Algunas bronquiolectasias por tracción en el pulmón derecho y lóbulo inferior izquierdo, no se observa panal. No se identificó derrame pleural ni neumotórax. Dilatación de la arteria pulmonar hasta 34,5 mm y de la aorta ascendente, mide 45 mm. Corazón con aparente dilatación leve del VD. Leve derrame pericárdico. Calcificaciones en arterias coronarias y la pared de la aorta, así como el origen de los troncos supraaórticos. Linfonodos mediastínicos paratraqueales superiores e inferiores derechos, prevasculares izquierdos, hiliares bilaterales y subcarinales de hasta 13 mm. Pequeña hernia hiatal por deslizamiento. Sin lesiones óseas de carácter agresivo. Calcificación del ligamento longitudinal anterior vertebral.
Impresión: Hallazgos pulmonares altamente sugerentes de neumonía por Covid 19. Dilatación de la arteria pulmonar y de la aorta ascendente. Enfisema pulmonar y algunos cambios fibróticos pulmonares bilaterales. Ateromatosis aortocoronaria. Hernia hiatal. Adenopatías mediastínicas e hiliares bilaterales.